TC de tórax

Hallazgos:
Ausencia del bronquio lobar superior derecho, posiblemente en contexto quirúrgico. Ocupación con contenido hipodenso en el bronquio para el lóbulo medio, asociado a imagen de condensación con epicentro en el aspecto posterior del lóbulo medio y lóbulo inferior derecho. Gran colección hidroaérea en el aspecto posterior del campo pulmonar derecho. Múltiples bronquiectasias por tracción, asociado a panalización periférica pulmonar derecha. Áreas parcheadas de vidrio esmerilado en el pulmón izquierdo, de mayor cuantía en el lóbulo inferior, de distribución predominantemente central y peribroncovascular. Se asocia a la presencia de leve retículo subpleural en lóbulo inferior izquierdo. Lesiones de aspecto secuelar en el lóbulo superior izquierdo. Derrame pleural derecho laminar. No se observa derrame pericárdico. Corazón de tamaño normal. Grandes vasos mediastínicos de trayecto y calibre normales. Ateromatosis aortocoronaria y vasos supraaórticos. Linfonodos hiliar izquierdo y periesofágico de 8 mm. Esclerosis del aspecto anterior de los arcos costales posteriores desde la segunda a la novena costilla derechas, hallazgos posiblemente en contexto secuelar. Cambios degenerativos de columna dorsal.

Impresión:
Gran colección hidroaérea que compromete el aspecto posterior del pulmón remanente a derecha. Imagen de condensación de la región posterior del lóbulo medio y lóbulo inferior derechos, asociado a ocupación del bronquio para lóbulo medio. Signos de lobectomía superior derecha. Enfermedad pulmonar difusa con elementos de fibrosis. Áreas parcheadas pulmonares izquierdas pudiesen tener origen inflamatorio - Infeccioso. No puede descartarse enfermedad pulmonar intersticial como posible origen. Derrame pleural derecho leve. Ateromatosis aortocoronaria vasos supraaórticos. Linfonodo hiliar izquierdo y peri esofágico, inespecíficos. Esclerosis costales derechas, posiblemente contexto secuelar.